Hallazgos: Árbol traqueo-bronquial principal permeable, leve dilatación engrosamiento de la tráquea y los bronquios principales con algunas secreciones en su interior. Persisten los signos de enfermedad pulmonar difusa, caracterizados por extensas aéreas de panalización en los lóbulos inferiores, principalmente a derecha asociado a bronquiolectasias por tracción, de mayor magnitud que en estudio previo. Extensa área de condensación basal derecho, no visualizada en estudio previo. Persiste de mayor tamaño el área de condensación y vidrio esmerilado en el segmento superior del lóbulo inferior derecho y el foco de vidrio esmerilado del lóbulo medio. Enfisema paraseptal en los lóbulos superiores sin variaciones significativas. Derrame pleural derecho de leve cuantía, de mayor magnitud en estudio previo Adenopatía de 16 mm paratraqueal inferior derecha, subcarinales e hiliares derechas parcialmente calcificadas, sin variaciones significativas. Aumento de calibre de la arteria pulmonar y sus ramas principales. Leve ateromatosis aórtica. Corazón aumentado de tamaño. No se observa derrame pericárdico. Fracturas costales antiguas a derecha.
Impresión: Enfermedad pulmonar difusa fibrosante, de patrón compatible con UIP, de leve mayor extensión respecto a estudios previos. Persisten área de condensación y vidrio esmerilado en pulmón derecho, de mayor extensión, con aparición de área de condensación en los segmentos basales inferiores, no visualizada en estudios previos, la cual puede estar en el contexto inflamatorio infeccioso. Se sugiere controlar evolución. Derrame pleural derecho de leve mayor cuantía, de mayor magnitud que en estudio previo. Resto del estudio sin cambios significativos.